Antecedentes: Screening.
Hallazgos: Tráquea y bronquios permeables. Enfisema pulmonar de predominio en los lóbulos superiores. Escasas opacidades en vidrio esmerilado de predominio basal, de distribución parcheada. No se observan focos de condensación o nódulos sospechosos. Superficies pleurales normales, sin derrame. Aorta torácica y arteria pulmonar de calibre conservado. Calcificaciones parietales aórticas. Stent en la coronaria derecha. Corazón de tamaño normal. No se observan adenopatías hiliares o mediastínicas.
Impresión: Enfisema pulmonar. Opacidades en vidrio esmerilado, posiblemente en el contexto una enfermedad intersticial relación a tabaco